TC de tórax

Hallazgos:
Examen limitado por artefacto de movimiento respiratorio. Árbol traqueo-bronquial principal permeable. Focos de condensación bibasales con disminución de volumen, asociados a moderado derrame pleural bilateral. Nódulo calcificado en el segmento lateral del LM, benigno. Pericardio sin alteraciones. Corazón de tamaño normal. Grandes vasos mediastínicos de trayecto y calibre normales. Defecto de llene lineal y periférico que compromete las venas yugular interna y braquiocefálica izquierdas. Adenopatía subcarinal de 12 mm. Restantes linfonodos mediastínicos de tamaño normal. Esqueleto torácico sin lesiones traumáticas ni infiltrativas evidentes. Sonda enteral con extremo infradiafragmatico. Catéter venoso central derecho con extremo en aurícula derecha.

Impresión diagnóstica:
Focos de condensación- atelectasia bibasales asociado a moderado derrame pleural bilateral. Adenopatía subcarinal, inespecíica. Signos de trombosis venosa yugular y braquiocefálica izquierdas.